Informe de TC de tórax
Antecedentes: Tos crónica. Esclerosis sistémica.
Hallazgos: Tráquea y bronquios permeables, de calibre conservado. No se observan focos de condensación o nódulos mayores de 3 mm. Pequeños granulomas calcificados. Opacidades de ocupación del espacio aéreo de distribución subpleural en las regiones superiores de ambos pulmones, mayor derecha, con dilatación bronquial en esta misma zonas. En la región inferior no se observa reticulado o signos enfermedad intersticial. Superficies pleurales sin engrosamientos o derrame. Arteria pulmonar de calibre conservado. Corazón de tamaño normal. Aorta torácica trayecto y calibre normal. Placas de ateroma en la pared aórtica, algunas de morfología compleja, gruesas y de contorno irregular. No se observan adenopatías mediastínicas o hiliares. Linfonodos cervicales inferiores y axilares normales. Esófago de calibre conservado. Nódulos tiroideos bilaterales, de hasta 14 mm. Estructura ósea sin lesiones destructivas o infiltrativas. Colelitiasis como hallazgo incidental.
Impresión diagnóstica: Opacidades subpleurales irregulares superiores bilaterales que pueden estar en contexto de una fibroelastosis pleuropulmonar. Aterosclerosis aórtica con placas de ateroma complejas en la aorta descendente.